Informe de TC de tórax

Descripción de hallazgos:
Árbol traqueobronquial principal permeable. Mayor engrosamiento de los septos broncovasculares y aumento del área de compromiso pulmonar por vidrio esmerilado bilateral, de distribución algo más periférica hacia los lóbulos superiores e inferiores. Además se han agregado focos de relleno alveolar y condensaciones, siendo más evidentes en la periferia de ambas bases pulmonares, particularmente en regiones posteriores de los LLII. Superficies pleurales y pericardio sin alteraciones. Corazón de tamaño normal. Grandes vasos mediastínicos de trayecto y calibre normal. Calcificaciones aórticas y en origen de la carótida común izquierda. Adenopatía paratraqueal inferior derecha de 11 mm y otra pequeña paraaórtica derecha de 7 mm en ligamento pulmonar. Resto de los linfonodos mediastínicos menores de 10 mm. No se observan lesiones óseas agresivas. Esteatosis hepática.

Impresión:
Aumento densidad y tamaño de las opacidades pulmonares multifocales y mayor engrosamiento de los septos. Hallazgos compatibles con neumonía COVID 19. Ateromatosis aórtica y de vasos supra aórticos.